TC de tórax
Hallazgos: Vía aérea principal permeable. Pequeñas impactaciones mucosas traqueales. No se observa imágenes de condensación. Pequeños nódulos de 3 y 4 mm, ubicados en segmentos anterior del LSI, superior del LII y basal lateral del LII (imágenes 123 y 162, 161 y 270). No se observa nódulos sospechosos. Pequeños nódulos calcificados bilaterales, benignos. Superficies pleurales y pericardio sin alteraciones. Corazón de tamaño normal. Placas cálcicas en vasos coronarios. Lesión quística ubicada en el tejido adiposo paracardíaco derecho, de contornos bien definidos y lobulados, que mide aproximadamente 24 x 21 mm en sus diámetros axiales principales x 18 mm de extensión cefalocaudal, no se observa calcificaciones, nódulos parietales, alteración del tejido adiposo circundante ni comunicación con la pleura, pericardio o estructuras vecinas. Esta lesión no presenta cambios significativos de tamaño respecto a resonancia de abdomen de 2017 pero no estaba presente en examen de 2013. Grandes vasos mediastínicos de trayecto y calibre normal. Ateromatosis de aorta descendente. Aislada calcificación de arteria carótida común izquierda. No se observa linfonodos mediastínicos ni axilares aumentados de tamaño. Esqueleto torácico sin lesiones traumáticas ni infiltrativas evidentes. Espondilosis dorsal. Hernia hiatal por deslizamiento. Quiste renal izquierdo de 13 mm y pequeños quistes hepáticos en el lóbulo izquierdo..
Impresión: Lesión quística paracardíaca derecha, de naturaleza indeterminada. Ateromatosis aortocoronaria y de carótida común izquierda. Pequeña hernia hiatal.